TOMOGRAFÍA COMPUTADA DE TÓRAX
DESCRIPCIÓN DE HALLAZGOS: Examen limitado por artefacto de movimiento respiratorio y adquisición en espiración. Adecuado contraste de arteria pulmonar y ramas principales. No se observa defectos de llene sugerentes de trombos. Tronco de la arteria pulmonar de calibre normal, mide 25 mm. Corazón globalmente aumentado de tamaño, especialmente con crecimiento de las aurículas. Leve cantidad de líquido pericárdico. Aorta torácica de calibre conservado. Placas de ateroma parietales parcialmente calcificadas aórticas y en troncos supraaórticos. Linfonodos mediastínicos de tamaño normal. Vía aérea principal permeable. No se observa focos de condensación. Fenómenos atelectásicos bibasales. Imágenes quísticas pulmonares derechas de hasta 25 mm, inespecíficas. No se observa derrame pleural. Vesícula biliar con finas calcificaciones parietales y aparentemente intraluminales, que sugieren vesícula en porcelana.
IMPRESIÓN: Examen sin evidencias de tromboembolía pulmonar. Cardiomegalia, con crecimiento biauricular. Leve derrame pericárdico. Ateromatosis cálcica aórtica y de troncos supraaórticos.